TOMOGRAFÍA COMPUTADA DE TÓRAX

DESCRIPCIÓN DE HALLAZGOS:
Árbol traqueo-bronquial principal permeable Cambios cicatriciales de lobectomía inferior derecha, con clips quirúrgicos en mediastino e hilio derecho. Pequeña opacidad nodular de 3 mm subpleural en el lóbulo superior izquierdo de aspecto no agresivo sin cambios. No han aparecido nuevos nódulos. No se observa derrame pleural. Corazón de tamaño normal. No se observa derrame pericárdico. Grandes vasos mediastínicos de trayecto y calibre conservados. No se observa linfonodos mediastínicos mayores a 10 mm. Catéter venoso central subclavio izquierdo, con extremo distal en vena cava superior Esqueleto torácico sin lesiones traumáticas ni infiltrativas.

IMPRESIÓN:
Control de cáncer pulmonar derecho operado, sin evidencia de recidiva o diseminación torácica.